TC de tórax

Antecedentes:
Enfermedad pulmonar difusa en estudio, vasculitis MPO.

Hallazgos:
Tráquea y bronquios principales permeables, de pared engrosada. Bronquiectasias y bronquiolectasias bilaterales de distribución asimétrica, con predominio derecho, la mayoría por tracción, asociadas a bandas parenquimatosas y tenue vidrio esmerilado. No se observa panalización. No se identifica nódulos pulmonares sospechosos ni focos de condensación. Derrame pleural laminar derecho. Superficie pleural lisa. Grandes vasos mediastínicos de calibre conservado. Escasas placas de ateroma calcificadas aórticas. Corazón de tamaño normal, no se observa derrame pericárdico. Catéter yugular derecho con extremo distal en vena braquiocefálica derecha. Linfonodos mediastínicos de hasta 9 mm. Hernia hiatal, con contenido adiposo, sin signos de complicación. Acuñamiento cuerpo vertebral T7. No se observa lesiones óseas infiltrativas.

Impresión diagnóstica:
Bronquiectasias bilaterales y cambios fibróticos pulmonares, de predominio derecho, que pueden estar en contexto enfermedad de base. Derrame pleural laminar derecho. Ateromatosis aórtica.